Descripción de hallazgos:
Examen técnicamente adecuado con suficiente a nivel de contraste en el tronco de la arteria pulmonar principal y en sus principales ramas. No se observan defectos de llene sugerente de trombos. El tronco de la arteria pulmonar mide hasta 20 mm. Relación VD / VI menor a 1, normal. Resto de de los grandes vasos mediastínicos de calibre y trayecto conservado. Corazón de tamaño normal. Superficie pericárdica sin alteraciones. No se observa linfonodos mediastínicos y de 10 mm de diámetro menor. Árbol traqueobronquial principal permeable. Pulmones adecuadamente insuflados. No se observa un foco de condensación ni nódulos sospechosos. Superficies pleurales sin alteraciones. Esqueleto torácico sin lesiones traumáticas ni destructivas evidentes.

Impresión:
Examen sin evidencia de tromboembolismo pulmonar.